TC DE TÓRAX
HALLAZGOS: Árbol tráqueo-bronquial principal permeable. Tubo endotraqueal a aprox. 3.8 cm de la carina. Bronquiectasias bilaterales, de predominio en lóbulos inferiores. Pequeñas opacidades centrolobulillares asociadas a algunas imágenes de árbol en brote, sugerentes de bronquiolitis infecciosa. En el segmento superior del lóbulo inferior derecho se observa una condensación lobulillar adyacente a estas imágenes en arbol en brote, tambien sugerente de un foco infeccioso. Grandes vasos mediastínicos de trayecto y calibre normal. No se observa derrame pleural. No se observa linfonodos mediastínicos aumentados de tamaño. Corazón de tamaño normal. Calcificaciones parietales a nivel del arco aortico y aorta descente. Sonda enteral avanzada a estomago. Vias venosas con extremo distal en VCS.
IMPRESIÓN: Bronquiectasias, con opacidades centrolobulillares y foco de condensación lobulillar, compatibles con proceso inflamatorio/infeccioso.